Tomografía computada de tórax
Hallazgos: Examen técnicamente adecuado, con buena opacificación de la arteria pulmonar y sus ramas. Se observa defecto de llene endovascular en arteria para el segmento basal anterior de LID. Tronco de la arteria pulmonar de 28 mm de diámetro. Relación VD/VI menor a 1. Grandes vasos mediastínicos sin alteraciones. Corazón de tamaño normal. Árbol traqueo-bronquial principal permeable. Pulmones adecuadamente insuflados, se observa dos focos de condensación de base pleura en LSD.
Impresión: Tromboembolismo pulmonar segmentario basal derecho, sin evidencias de hipertensión pulmonar ni de sobrecarga ventricular derecha. Focos de condensación en LSD, pueden estar en el contexto de cuadro inflamatorio infeccioso. Correlacionar con antecedentes clínicos.